DESCRIPCIÓN DE HALLAZGOS: Tráquea y bronquios principales permeables. No se observa imágenes de condensación. Nódulo redondeado con calcificación central de 5 mm en el segmento superior del lóbulo inferior derecho (imagen 163), benigno. Ha aumentado de tamaño un nódulo sólido lingular (imagen 184), que actualmente mide 5 mm (antes medía 2 mm). Se identifican otros nódulos pequeños subpleurales y pericisurales, sin cambios respecto a estudio anterior. Enfisema paraseptal leve, sin evidencias de progresión. Tenues densidades micronodulares en vidrio esmerilado en los lóbulos superiores de predominio periférico, posiblemente bronquiolitis respiratoria en relación a hábito tabáquico. Atelectasias subsegmentarias de la língula inferior, lóbulo medio y ambos lóbulos inferiores. Corazón de tamaño normal. Pericardio sin alteraciones Grandes vasos mediastínicos de trayecto y calibre normales. Calcificaciones parietales de la aorta. No se observa linfonodos mediastínicos aumentados de tamaño. Cambios degenerativos de la columna dorsal. No se observa lesiones óseas infiltrativas ni destructivas. Nódulos tiroideos derechos calcificados.
IMPRESIÓN: Aumento significativo de tamaño de nódulo pulmonar lingular. El resto de los nódulos permanece sin cambios. Enfisema pulmonar leve, sin signos de progresión. Ateromatosis aórtica. Nódulos tiroideos derechos.